TC de tórax

Descripción de hallazgos:
Vía aérea principal permeable. No se observa focos de condensación ni derrame pleural. Nódulos sólidos de 5 mm y 2 mm en segmento superior del lóbulo inferior derecho, sin variaciones respecto a TC previa. Grandes vasos mediastínicos de trayecto y calibre normales. Corazón de tamaño normal. Linfonodos mediastínicos e hiliares de tamaño normal.

Impresión:
Nódulos pulmonares derechos de naturaleza indeterminada, estables en tamaño.